Descripción de hallazgos:
Tráquea y bronquios permeables. Persiste masa pulmonar sólida periférica de base pleural en el lóbulo inferior izquierdo, que mide 43 mm en su diámetro mayor en el plano axial (previo 42 mm). Se han resuelto casi completamente los focos de condensación y vidrio esmerilado bilaterales, persistiendo algunas bandas atelectásicas en el pulmón izquierdo y tenue vidrio esmerilado peribroncovascular en el pulmón derecho. Atelectasia parcial del lóbulo medio. No se ha agregado derrame pleural. Leve engrosamiento pleural izquierdo, algo nodular. Persiste nódulo de 3 mm en lóbulo medio, que no ha variado respecto del control previo. Corazón de tamaño normal. Arteria pulmonar sin variación. Aorta de calibre normal, elongada. No se han agregado adenopatías mediastínicas. Linfonodos calcificados en hilio pulmonar derecho y en mediastino. Pequeña hernia del hiato por deslizamiento. Cambios degenerativos de la columna dorsal y desviación dextroconvexa. Fracturada con acuñamiento anterior y leve compromiso del muro posterior de T12, no ha variado respecto del control previo. No se han agregado lesiones óseas destructivas.

Impresión:
Masa pulmonar en el lóbulo inferior izquierdo estable en tamaño. Resolución de los focos condensantes pulmonares bilaterales. Resto sin cambios significativos respecto tomografía computada previa 26 de junio del 2018.